Hallazgos:
Vía aérea principal permeable. En el parénquima pulmonar no se identifican focos de condensación ni nódulos. Engrosamiento septal difuso, asociado a focos de vidrio esmerilado en zonas de declive de los lóbulos superior e inferior derecho, compatible con congestión. Atelectasias subsegmentarias basales derechas. Derrame pleural moderado a derecha con densidad de aguda y, leve derrame pleural izquierdo, con componente intracisural, de leve menor cuantía que en estudio previo. No se identifica neumotórax. No se observa derrame pericárdico. Corazón aumentado de tamaño. Calcificaciones coronarias. Marcapasos pectoral izquierdo, con electrodos con extremo distal en atrio derecho, ápice del VD y pared lateral del izquierdo. Ateromatosis calcificada aórtica y en los vasos supraaórticos. Tronco de la arteria pulmonar levemente dilatado de hasta 32 mm de diámetro, similar a estudio anterior. Aorta de calibre conservado. No se observan adenopatías mediastínicas, hiliares ni axilares. No significa lesiones óseas traumáticas ni agresivas. Cambios degenerativos dorsales.

Impresión diagnóstica:
Derrame pleural bilateral, mayor a derecha, de leve menor cuantía en estudio previo. Signos de congestión pulmonar. Cardiomegalia. Dilatación del tronco pulmonar, sin cambios. Ateromatosis aórtica de vasos suraaórticos.